INFORME DE TC DE TÓRAX
HALLAZGOS: Árbol traqueo bronquial principal permeable. Existen múltiples bronquiectasias bilaterales, en língula y en lóbulo medio. Ha aumentado la impactación mucosa del lóbulo inferior izquierdo asociado a opacidades nodulares centrolobulillares bilaterales de morfología en árbol en brote. Sin patrón de mosaico Pequeños focos de condensación en la base del pulmón izquierdo. Nódulos pulmonares visibles en estudio previo sin cambios. Los grandes vasos mediastínicos son de trayecto y calibre normales. Aorta ascendente mide 24 mm , descendente 19 mm y tronco de la arteria pulmonar 20 mm Reservorio de quimioterapia en pared torácica anterior derecha con catéter con extremo en vena cava superior sin trombosis. No se observa derrame pleural. No hay evidencias de linfonodos mediastínicos mayores de 10 mm. Linfonodos cervicales inferiores izquierdos con leve aumento de tamaño al comparar con estudio anterior Corazón de tamaño normal. Leve cantidad de líquido pericárdico.
IMPRESIÓN: Bronquiectasias asociadas a zonas de impactación mucosa en los segmentos lóbulo inferior izquierdo, língula y lóbulo medio. Nódulos centrolobulillares en árbol en brote en el LII compatibles con bronquiolitis. Pequeños nódulos pulmonares de naturaleza de indeterminada sin cambios respecto a examen anterior. Linfonodos cervicales inferiores izquierdos levemente aumentados de tamaño.